Hallazgos:
Árbol traqueo-bronquial principal permeable. Pequeño traqueocele posterolateral derecho. Pulmones adecuadamente insuflados, sin imágenes de condensación ni nódulos. Superficies pleurales y pericardio sin alteraciones. Corazón de tamaño normal. Grandes vasos mediastínicos de trayecto y calibre normales. No se observa linfonodos mediastínicos aumentados de tamaño. Esqueleto torácico sin lesiones. Pequeña hernia hiatal por deslizamiento.

Impresión:
Examen sin evidencia diseminación de primario conocido en el tórax.